TC DE TÓRAX
HALLAZGOS: Árbol traqueobronquial principal permeable. Pulmones adecuadamente insuflados, sin imágenes de condensación ni nódulos sospechosos. Pequeños nódulos calcificados de 2 mm bilaterales, benignos. Escaso enfisema centrolobulillar derecho. Superficies pleurales y pericardio sin alteraciones. Corazón de tamaño normal. Grandes vasos mediastínicos de trayecto y calibre normales. No se observan linfonodos mediastínicos aumentado de tamaño. Esqueleto torácico sin lesiones traumáticas ni infiltrativas evidentes. Nódulo suprarrenal derecho de 30 mm, con densidad de -2 UH. Pequeña hernia diafragmática posterior izquierda con contenido adiposo.
IMPRESIÓN DIAGNÓSTICA: Escaso enfisema pulmonar. Nódulo suprarrenal derecho con caracteres de adenoma.